Hallazgos:
Árbol traqueo-bronquial principal permeable. Pulmones adecuadamente insuflados, sin imágenes de condensación ni nódulos sospechosos. Superficies pleurales y pericardio sin alteraciones. Corazón de tamaño normal. Grandes vasos mediastínicos de trayecto y calibre normales. Catéter venoso con extremo en el VD Trombosis de la vena yugular interna izquierda y tronco braquiocefálico. Masa con contenido de partes blandas en el mediastino anterior ha disminuido significativamente de tamaño, medía 5,6 x 4,2 cm y actualmente mide aproximadamente 2.8 x 1.6 cm en el mismo nivel. No se observan los signos evidentes de invasión de la vena cava. La lesión contacta a la aorta ascendente, tronco de la arteria pulmonar y tronco arterial braquiocefálico, sin signos de invasión. No se observan linfonodos mediastínicos aumentados de tamaño. Adenopatía hiliar derecha de 14 mm, de leve menor volumen que en estudio anterior. Esqueleto torácico sin lesiones traumáticas ni infiltrativas evidentes.

Impresión:
Masa mediastínica anterior compatible con diagnóstico de referencia, de menor tamaño que en el estudio anterior. Trombosis de la vena yugular interna y tronco braquiocefálico izquierdo. Catéter venoso en el VD.